Informe de TC de tórax
Hallazgos: Escaso neumotórax derecho y enfisema de la pared torácica ipsilateral de aspecto residual. Derrame pleura laminar bilateral, de mayor densidad a derecha, con extremo de tubo pleural a este nivel. Foco de condensación que compromete subsegmentos posteriores del lóbulo inferior derecho. Masa en mediastino medio, centrada a nivel paratraqueal derecho, que mide 60 x 50 x 43, con elemento metálico en su interior, que contacta la pleura mediastínica, la tráquea, el bronquio principal derecho y las venas innominada y cava superior, sin desplazar las estructuras, con pérdida del plano graso con éstas. Hay un par de adenopatías a ese nivel, de 13 mm de diámetro mayor. No se observan otras adenopatías mediastínicas ni hiliares. No se observa neumomediastino. Corazón de tamaño normal. No se observa derrame pericárdico. Grandes vasos mediastínicos de trayecto y calibre normales. Esqueleto torácico sin lesiones traumáticas ni destructivas.
Impresión: Masa en el mediastino medio, con cambios post biopsia a este nivel. Escaso neumotórax derecho y enfisema de la pared torácica, de aspecto residual. Derrame pleural laminar bilateral, con aparente componente hemático a derecha. Foco de condensación en el lóbulo inferior derecho.